TC de tórax

Hallazgos:
Vía aérea principal permeable. Extenso compromiso pulmonar bilateral tanto periférico como peribroncovascular caracterizado por vidrio esmerilado y condensación, el vidrio esmerilado predomina en las regiones anteriores y superiores y las condensaciones hacia posterior y en las bases. No se observa derrame pleural. Grandes vasos mediastínicos de calibre normal. Stent en tronco coronario izquierdo. Corazón de tamaño normal, no se observa derrame pericárdico. Tampoco linfonodos mayores de 10 mm. No se observan lesiones óseas de carácter agresivo.

Impresión:
Extensa neumonía multifocal con patrón altamente sugerente de Covid 19.